Antecedentes: Dorsalgia izquierda. Obs tromboembolismo pulmonar.
Descripción de hallazgos: En el territorio vascular pulmonar no se observan defectos de llene que sugieran trombos. El tronco de la arteria pulmonar es de calibre normal. Corazón de tamaño normal. La relación VD - VI es menor de 1. Aorta torácica de trayecto y calibre conservado. Placas de calcio en el cayado aórtico. No se observan adenopatías hiliares o mediastínicas. Tráquea y bronquios permeables. No se observan focos de condensación ni nódulos sospechosos. Bandas atelectásicas basales bilaterales. No se observa derrame pleural. Estructura ósea sin lesiones destructivas o infiltrativas. No se observan fracturas. En la pared torácica no se identifican procesos expansivos o colecciones.
Impresión: Examen sin hallazgos sugerentes de tromboembolismo pulmonar. Bandas atelectásicas basales.